Tomografía computada de tórax

Hallazgos:
Aorta torácica y de calibre conservado, sin imágenes parietales espontáneamente hiperdensas ni flap de disección, presenta placas ateromatosas parcialmente calcificadas parietales, así como en los troncos supraaórticos, los que se encuentran elongados. En la región cervical derecha se identifica una imagen ovalada que sigue el comportamiento de las estructuras vasculares tras la administración de medio de contraste, que mide aproximadamente 45 x 57 mm, que se encuentra comunicada con la porción proximal de la arteria carótida común izquierda a través de un fino cuello de 2 mm de diámetro, ubicado a aproximadamente 4 mm de su origen. La carótida nace de un tronco común con la arteria braquiocefálica. La lesión descrita ejerce efecto de masa sobre las estructuras adyacentes, desplazando la arteria carótida común derecha y la tráquea superior. Origen del tronco celiaco, arteria mesentérica superior y arterias renales permeables. Tronco de la arteria pulmonar aumentado de calibre hasta 36 mm. Corazón aumentado de tamaño, con crecimiento del ventrículo izquierdo. Calcificaciones en arterias coronarias. Leve cantidad de líquido pericárdico. Linfonodos mediastínicos de tamaño normal. Vía aérea principal permeable, con algunas secreciones en el lumen de la tráquea y bronquio fuente izquierdo. No se observa focos de condensación. Opacidades reticulares pulmonares bilaterales de predominio periférico y basal, asociado a bronquiolectasias por tracción, principalmente en lóbulo medio y lóbulos inferiores. No se observa panalización. No se observa derrame pleural ni neumotórax. Alteración difusa de la estructura y densidad del esqueleto torácico, con múltiples fracturas costales y vertebrales, y una masa de partes blandas paravertebral izquierda a nivel de T10. Catéter venoso yugular derecho con extremo en aurícula derecha.

Impresión:
Pseudoaneurisma cervical derecho dependiente de la región proximal de la arteria carótida común izquierda. Ateromatosis cálcica aórtica, de troncos supraaórticos y de arterias coronarias. Aumento de calibre del tronco de la arteria pulmonar, que puede traducir cierto grado de hipertensión pulmonar. Cardiomegalia. Signos de enfermedad pulmonar intersticial difusa con elementos de fibrosis. Alteración difusa del esqueleto torácico, múltiples fracturas y masa paravertebral izquierda, compatibles con diagnóstico de referencia.